HALLAZGOS:
Tráquea y bronquios principales permeables. No se observa focos de condensación. Nódulo sólido en el segmento superior del lóbulo inferior derecho de 5 mm (imagen 182), sin cambios. Nódulo sólido en segmento lingular de 6 sin cambios. Además se observa un nódulo de 2-3 mm de diámetro, de menor tamaño que en examen de Noviembre (imagen 149). Los restantes nódulos miden menos de 3mm. No se observa derrame pleural. Pericardio sin alteraciones. Corazón de tamaño normal. Grandes vasos mediastínicos de trayecto y calibre normales. Ateromatosis calcificada de la aorta. Persisten algunas placas ateromatosas hipodensas y ulceradas en aorta descendente, sin cambios significativos. Calcificaciones en arterias coronarias y troncos supra-aórticos. Reservorio de quimioterapia en región pectoral derecha con extremo distal del catéter en vena cava superior. Persisten los linfonodos paracardíacos derechos de hasta 8 mm. Los restantes grupos nodales mediastínicos no presentan cambios significativos. Lesión de estirpe lipomatosa subescapular izquierda sin cambios No se observa lesiones óseas traumáticas ni destructivas.

IMPRESIÓN DIAGNÓSTICA:
Estabilidad de los nódulos pulmonares, excepto uno en la língula que ha disminuido de tamaño. Adenopatías paracardíacas derechas, sin cambios significativos. Resto del estudio sin cambios significativos.